Tomografía computada de tórax
Descripción de hallazgos: Árbol tráqueo-bronquial principal permeable. Grandes vasos mediastínicos de trayecto y calibre normal. Placas ateromatosas en aorta torácica, algunas de ellas calcificadas. Pulmones bien insuflados, sin imágenes de condensación. Patrón de aumento de densidad en vidrio esmerilado y reticulado periférico con aspecto de una enfermedad intersticial. Nódulo de 4mm en el segmento inferior de la língula. Nódulo de 3,5mm en el segmento apical del lóbulo superior derecho. Nódulo de 3mm en el segmento lateral del lóbulo medio. No se observa derrame pleural. No se observa linfonodos mediastínicos aumentados de tamaño. Calcificación de linfonodos subcarinales. Corazón de tamaño normal.
Impresión: Signos de enfermedad pulmonar intersticial sin elementos de fibrosis evidente. Nódulos pulmonares de naturaleza indeterminada. Aterosclerosis aortica.